Hallazgos: Vía aérea principal permeable. Focos de condensación peribroncovasculares bilaterales que comprometen principalmente los lóbulos inferiores, y en menor medida la língula y el lóbulo medio, que se asocian a bronquiectasias y bronquioloectasias por tracción, y que en estudio previo correspondían fundamentalmente a áreas de vidrio esmerilado. No se observa panalización. Las opacidades nodulares en vidrio esmerilado visibles en TC previo han disminuido significativamente de tamaño. Algunas calcificaciones pulmonares en el lóbulo inferior derecho. Material de sutura en la periferia del pulmón derecho. No se observa derrame pleural. Grandes vasos mediastínicos de calibre conservado. Corazón de tamaño normal. Linfonodos mediastínicos paratraqueales bilaterales inferiores y subcarinales de hasta 8 mm. Fractura antigua del cuarto arco costal derecho.
Impresión: Control de neumonia organizada con aparición de focos de condensación asociados a fibrosis, respecto a estudio de 2011.